Hallazgos:
Árbol tráqueo-bronquial principal permeable. Arquitectura pulmonar conservada. No se observan focos de condensación. Atelectasia subsegmentaria en el segmento basal medial del LII. Los nódulos pulmonares que se controlan en el LM, LID y LII mantienen su tamaño de hasta 5 mm (im 108, 112 y 113). No se identifican nuevos nódulos. Superficie pleural y pericárdica sin alteraciones. Grandes vasos mediastínicos de calibre y trayecto conservados. Placas parietales calcificadas de los vasos supraaórticos sin cambios. Corazón de tamaño normal. No se observan linfonodos mediastínicos aumentados de tamaño. Suturas metálicas en mediastino posterior e inferior y cambios postquirúrgicos de gastrectomía total. Hernias diafragmáticas posteriores, sin cambios. Nódulos tiroideos derechos. Esqueleto óseo sin lesiones traumáticas ni infiltrativas. Persiste el foco esclerótico en el cuerpo vertebral de T11, de aspecto no agresivo, sin cambios.

Impresión:
Control de nódulos pulmonares, sin cambios respecto a estudio previo. Atelectasia subsegmentaria basal medial izquierda.